Informe de TC de tórax
Hallazgos: Árbol tráqueo-bronquial principal permeable. Tubo traqueal a menos de 2 cm de la carina. Grandes vasos mediastínicos de trayecto y calibre normal. Extensas condensaciones bilaterales con broncograma aéreo y focos en vidrio esmerilado, de distribución gravitatoria dependiente que impresionan de mayor cuantía que en examen previo de 27/03/2012. Derrame pleural bilateral leve a moderado. Linfonodos mediastínicos levemente aumentados de tamaño. Corazón aumentado de tamaño. Leve derrame pericárdico. Vias venosas derechas con extremo distal en aurícula derecha. Vía venosa izquierda con extremo distal insinuado en tronco venoso braquiocefálico izquierdo Sonda enteral avanzada hasta abdomen
Impresión: Condensaciones bilaterales de mayor cuantía que en examen previo concordantes con SDRA.. Derrame pleural bilateral moderado.